HALLAZGOS:
Los pequeños nódulos pulmonares visualizados en estudio previo no presentan cambios significativos. Dos de ellos son actualmente tenuemente visibles, específicamente los ubicados en el lóbulo superior izquierdo. No se observan focos de condensación. Superficies pleurales normales. Grandes vasos de configuración y calibre conservado. Ateromatosis aórtica. Corazón de tamaño normal. No se observa linfonodos hiliares o mediastínicos aumentados de tamaño. Glándulas suprarrenales normales. Litiasis renal derecha. Quistes hepáticos.

IMPRESIÓN:
Control de nódulos pulmonares, sin cambios significativos al comparar con estudio anterior.